Descripción de hallazgos:
Árbol traqueo-bronquial principal permeable. En el segmento superior del lóbulo inferior izquierdo se identifica una condensación de base pleural amplia y bordes convexos, paravertebral, mide 58 x 35 x 116 mm en sus ejes mayores anteroposterior, transverso y cefalocaudal. Determina disminución de calibre del bronquio para el segmento superior del lóbulo inferior izquierdo y contacta el aspecto posterior del bronquio principal izquierdo, el bronquio segmentario para la língula y la vena pulmonar inferior. También contacta en algunas porciones la aorta descendente en casi 180° de la circunferencia. Se identifican múltiples nódulos pulmonares sólidos de distribución aleatoria que alcanzan hasta los 5 mm y son más numerosos en ambos lóbulos superiores. No se observa derrame pleural. Corazón de tamaño normal. No se aprecia derrame pericárdico. Grandes vasos mediastínicos de trayecto y calibre normales. Adenopatías hiliares izquierdas y mediastínicas subcarinal de hasta 15 mm en su eje menor. Esqueleto torácico sin evidencia de lesiones destructivas.

Impresión:
Condensación pulmonar izquierda de aspecto neoplásico, asociada a múltiples nódulos pulmonares con aspecto de implantes secundarios. Adenopatías mediastínicas e hiliares izquierdas.